TC de tórax
Hallazgos: Árbol tráqueo-bronquial principal permeable. Las opacidades en vidrio esmerilado de patrón peribroncovascular en lóbulo medio y língula, y los focos de relleno alveolar y vidrio esmerilado en segmento basal posterior del lóbulo inferior izquierdo han desaparecido casi por completo. Persisten atelectasias subsegmentarias basales bilaterales en lóbulo medio y en língula. No se observa focos de condensación. No se observa nódulos de aspecto sospechoso. No se observa derrame pleural ni neumotórax. Corazón de tamaño normal. Leve a moderado derrame pericárdico. Grandes vasos mediastínicos de trayecto y calibre conservados. Catéter de reservorio pectoral derecho con extremo distal en aurícula derecha. No se observan linfonodos mediastínicos ni hiliares aumentados de tamaño. No se observa lesiones óseas traumáticas ni destructivas en el esqueleto torácico.
Impresión: Disminución significativa de los focos de relleno y vidrio esmerilado de aspecto inflamatorio infeccioso. Leve a moderado derrame pericárdico sin cambios significativos. Examen sin evidencias de diseminación intratorácica de primario conocido.